Hallazgos: Árbol traqueo-bronquial principal permeable. Distorcion de la arquitectura pulmonar caracterizada por panal de distribución subpleural, con gradiente apico-basal, bronquiectasias cilíndricas, Bronquiectasias y bronquielectasias por tracción, sin cambios significativos. Focos nodulares basales derechos en el interior de las imágenes quísticas. Superficies pleurales y pericardio sin alteraciones. Corazón de tamaño normal. Grandes vasos mediastínicos de trayecto y calibre normales. Ateromatosis cálcica de la aorta, arterias coronarias y vasos supraaorticos. Linfonodos mediastínicos de similar número y cantidad que en estudio previo, todos menores a 10 mm en su eje menor. Acuñamiento del cuerpo vertebral de T11 y cambios degenerativos de la columna dorsal.
Impresión: Extensa fibrosis pulmonar con patrón UIP, sin cambios significativos. Acuñamiento del cuerpo vertebral de T11. Ateromatosis aortica, coronaria y de vasos supraaórticos.